Hallazgos:
Vía aérea principal permeable. Masa pulmonar bien delimitada de densidad heterogénea, ubicada en el segmento superior del lóbulo inferior derecho, de aproximadamente de 32 x 28 mm, que determina discreta retracción de la pleura adyacente. No se observa otros nódulos pulmonares ni derrame pleural. Grandes vasos del mediastino permeables y de calibre conservado, con algunas placas de ateroma calcificadas aórticas. Corazón de tamaño normal. No se observa derrame pericárdico. Linfonodos mediastínicos de tamaño normal. No se observa adenopatías hiliares ni axilares. Pequeños linfonodos calcificados en el hilio izquierdo. Lesiones osteolíticas en el 8ª arco costal anterior derecho, fracturada; en la glenoides izquierda; en el cuerpo vertebral de T11 y en elementos posteriores de las vértebras dorsales cuarta y octava. Otra lesión ósea mixta en el vértice de la escápula a derecha, con reacción perióstica de tipo agresivo. Dudosa lesión hipodensa en el tercio proximal de la clavícula derecha, sin clara destrucción de la cortical.

Impresión:
Masa pulmonar del lóbulo inferior izquierdo de aspecto neoplásico. Lesiones osteolíticas bilaterales de aspecto secundario. Ateromatosis aórtica.